Informe de TC de tórax

Hallazgos:
Vía aérea principal permeable. No se identifican imágenes de condensación. Algunos nódulos pulmonares bilaterales de entre 2 y 6 mm (imágenes 107, 164, 193, 197, 221, 223, 226, 251, 263, 267 y uno de mayor tamaño en el segmento basal lateral del lóbulo inferior izquierdo, imagen 290). Existen otras pequeñas opacidades nodulares poligonales y adosadas a cisuras, que pudieran corresponder a linfonodos intrapulmonares. No se observa derrame pleural. Pericardio fino. Corazón de tamaño normal. Grandes vasos mediastínicos de trayecto conservado. Arteria pulmonar mide 29 mm. Múltiples adenopatías periaórticas del ligamento pulmonar y retrocrurales, las de mayor tamaño hasta 13 mm. Linfonodos subcarinales de hasta 10 mm. No se observan lesiones óseas traumáticas ni destructivas en el esqueleto torácico.

Impresión diagnóstica:
Numerosas adenopatías periaórticas y retrocrurales que pueden estar en contexto de síndrome linfoproliferativo. Nódulos pulmonares bilaterales de naturaleza indeterminada.